DESCRIPCIÓN DE HALLAZGOS: Se observa adecuada representación del tronco de la arteria pulmonar y sus ramas. La relación del ventrículo derecho e izquierdo es mayor a 1. El tronco de la arteria pulmonar mide 39 mm de diámetro. No se observa defectos de llenado endoluminales en arteria pulmonar y sus ramas. Atelectasias subsegmentarias bibasales. Banda parenquimatosa de aspecto cicatricial en la língula que determina bronquiectasias por tracción a este nivel. No se observa derrame pleural. Derrame pericárdico laminar. No se identifica dilatación de arterias bronquiales ni atenuación en mosaico.
IMPRESIÓN: Examen negativo para TEP actual. Prominencia del tronco de la arteria pulmonar asociado a aumento de tamaño del ventrículo derecho, en el contexto de hipertensión pulmonar. Derrame pericárdico laminar.